INFORME DE TC DE TÓRAX
HALLAZGOS: Vía aérea principal permeable. Tubo traqueal a 34 mm de la carina. El compromiso pulmonar descrito previamente actualmente corresponde a vidrio esmerilado tenue difuso, sin focos de condensación, asociado a leve engrosamiento septal liso bibasal y algunas bandas parenquimatosas. Derrame pleural derecho leve y laminar izquierdo. No se observa neumotórax. Nódulos tiroideos bilaterales hipodensos. Grandes vasos mediastínicos permeables. Corazón sin cambios. No se observa derrame pericárdico. Sonda enteral avanzada a abdomen. Catéter yugular derecho con extremo distal en aurícula derecha y catéter yugular izquierdo con extremo insinuado vena cava superior. No ha aparecido lesiones óseas de carácter agresivo. No se observaron adenopatías.